TC de tórax
Hallazgos: Adecuado contraste de arteria pulmonar y ramas principales. Examen con artefacto de movimiento respiratorio. No se observa defectos de llene sugentes de trombos. Arteria pulmonar de calibre normal, mide 27 mm.a nivel del tronco. Corazón de tamaño conservado, la relación ventrículo derecho-ventrículo izquierdo es menor a 1. Aorta permeable de calibre normal, con placas de ateroma calcificadas parietales y en tronco supraaórticos. Calcificaciones en el plano valvular mitral y en arterias coronarias. Tráquea permeable. Disminución de calibre de los bronquios para los segmentos basales de los lóbulos inferiores, puede ser hipoventilatoria. Foco de condensación y atelectasia basal derecho. Fenómenos atelectásicos basales izquierdos. Discreto engrosamiento septal pulmonar bilateral, que puede traducir edema interesticial. Ascendo del hemidiafragma derecho. Imagen hipodensa hepática derecha de aproximadamente 18 mm. Vesícula biliar sobre distendida en los segmentos visibles del abdomen, sin alteraciones del tejido adiposo circundante. Hipercifosis de la columna dorsal. Pequeña hernia hiatal por deslizamiento. Vía venosa yugular izquierda, con extremo en vena cava superior.
Impresión: Examen sin evidencias de tromboembolismo pulmonar. Ascenso del hemidiafragma derecho, que puede corresponder a parálisis diafragmática. Foco de condensación basal derecho. Ateromatosis cálcica de aorta, arterias coronales y troncos supraaórticos. Lesión focal hipodensa hepática, que puede corresponder a quiste. Pequeña hernia hiatal por deslizamiento.